TC de tórax
Hallazgos: Tráquea y bronquios principales permeables. El derrame pleural derecho visualizado en examen previo ha aumentado considerablemente, ocupando todo el espacio pleural derecho y determinando una atelectasia completa del pulmón derecho excepto un pequeño segmento del lóbulo medio que permanece aireado. La lesión nodular basal derecha, que aparentemente correspondía a una atelectasia redonda descrita en examen anterior, ahora forma parte del pulmón atelectasiado, por lo que no es posible controlarla, sin embargo se visualizan las estructuras vasculares en su interior y no se observan áreas hipodensas que sugieran reemplazo del parénquima a este nivel. En el parénquima pulmonar izquierdo destaca leve enfisema de predominio centrolobulillar. No se observan otras imágenes nodulares mayores de 3mm. Grandes vasos mediastínicos de trayecto y calibre conservado. Ateromatosis cálcica aórtica. Corazón de tamaño normal, con leve cantidad de líquido pericárdico, similar a estudio previo. Linfonodos hilares y mediastínicos de tamaño normal. Hernia hiatal.
Impresión diagnóstica: Derrame pleural derecho masivo, con significativo aumento respecto a examen anterior y determinando atelectasia del pulmón ipsilateral. Enfisema pulmonar. Ateromatosis aórtica. Hernia hiatal por deslizamiento.